TC de tórax
Descripción de hallazgos: Examen técnicamente adecuado, con buena opacificación de la arteria pulmonar y sus ramas. No se observan defectos de llene en el árbol arterial pulmonar compatibles con trombos. Tronco de la arteria pulmonar de 27 mm de diámetro. Cámaras cardiacas de tamaño aumentado, aparentemente a expensas de cámaras izquierdas, con relación VD/VI < 1. Grandes vasos mediastínicos sin alteraciones. Calcificaciones parietales en arco aórtico y aorta descendente, anillo valvular aórtico y coronaria descendente anterior. No se observan linfonodos mediastínicos aumentados de tamaño. Superficies pleurales y pericardio sin alteraciones. Árbol traqueo-bronquial principal permeable. Pulmones adecuadamente insuflados, sin imágenes de condensación ni nódulos. Área de atrapamaneto aéreo en el segmento superior del lóbulo inferior izquierdo. Esqueleto torácico sin lesiones traumáticas ni infiltrativas evidentes.
Impresión diagnóstica: Examen sin evidencias de tromboembolismo pulmonar. Calcificación de la válvula aórtica, coronarias, arco aórtico y aorta descendente.